Hallazgos: Árbol traqueo-bronquial principal permeable. Se han hecho evidentes múltiples nódulos pulmonares bilaterales de distribución aleatoria y distintos tamaños, de hasta 8 mm. No se observa focos de condensación. Atelectasias subsegmentarias en los lóbulos inferiores. Moderado derrame pleural bilateral, de mayor cuantía que en estudio previo. Moderado derrame pericárdico. Corazón de tamaño normal. Grandes vasos mediastínicos de trayecto y calibre normales. Calcificación severa de la válvula aórtica. Ateromatosis cálcica del arco aórtico. Leve aumento de calibre del tronco arteria pulmonar hasta 30 mm. No se observa linfonodos mediastínicos comentados de tamaño. Esqueleto torácico sin lesiones traumáticas ni destructivas. Aumento de la densidad del tejido adiposo subcutáneo de la pared torácica compatible con edema.
Impresión diagnóstica: Nódulos pulmonares bilaterales compatibles con implantes secundarios. Moderado derrame pleural bilateral y pericárdico, mayores que en examen previo. Esclerosis valvular aórtica, ateromatosis cálcica aórtica.